Descripción de hallazgos: Vía aérea principal permeable. Leve enfisema pulmonar centrolobulillar. No se observa imágenes de condensación. Tres nódulos pulmonares sólidos en el segmento apical del lóbulo superior derecho de hasta 10 mm. Dos nódulos de 2 y 5 mm en el segmento apicoposterior del lóbulo superior izquierdo. Nódulo subpleural de 5 mm en el segmento superior del lóbulo inferior izquierdo. Nódulo de 8 mm en segmento basal anteromedial del lóbulo inferior izquierdo. Nódulo de 9 mm en vidrio esmerilado en el LSI. No se observa derrame pleural. Aorta permeable de calibre conservado, con algunas placas de ateromas parcialmente calcificadas parietales y en troncos supraaórticos, estos dos últimos algo elongados. El tronco de la arteria pulmonar mide 33 mm. Corazón de tamaño normal, con calcificaciones en arterias coronarias. No se observa linfonodos mediastínicos mayores de 10 mm. Nódulos sólidos que comprometen el tejido adiposo subcutáneo y los planos musculares de la pared toracoabdominal posterior derecha.
Impresión: Nódulos pulmonares bilaterales de naturaleza indeterminada. Aumento de calibre de la arteria pulmonar. Nódulos sólidos de la pared tóraco abdominal derecha, que pueden corresponder a implantes secundarios. Ateromatosis cálcica de aorta, troncos y supraaórticos y arterias coronarias.